Descripción de hallazgos:
No se observan defectos de llenado en el territorio vascular pulmonar. El tronco de la arteria pulmonar principal mide 28 mm. La relación ventrículo derecho-ventrículo izquierdo es menor de 1. Pericardio normal. La aorta ascendente mide 38 mm y la aorta descendente 25 mm. Placas calcificadas en aorta descendente y arterias coronarias. Engrosamiento bronquial bilateral y tenues opacidades en vidrio esmerilado adyacentes No se observan focos de consolidación pulmonar ni nódulos. Superficies pleurales normales.

Impresión:
Sin hallazgos de tromboembolismo pulmonar. Signos inflamatorios bronquiales. Ateromatosis aortica y de arterias coronarias.